Hallazgos: Árbol tráqueo-bronquial principal permeable. Disminución de volumen con opacidades irregulares y algunas calcificaciones asociado a bronquiectasias por tracción en el segmento apical del lóbulo superior derecho de aspecto cicatricial. Fibrosis periosteofitaria en lóbulo inferior derecho. Banda gruesa cicatricial en lóbulo superior izquierdo. Nódulo del lóbulo inferior derecho sin cambios al comparar con estudio anterior. Dada aparecido engrosamiento bronquial y opacidades lineales ni nódulos centrolobulillares en el segmento anterior del lóbulo inferior derecho. No se observa derrame pleural. Corazón de tamaño normal. Calcificaciones en la válvula aórtica. Grandes vasos mediastínicos de trayecto y calibre normal. Aorta con calcificaciones parietales. No se observa linfonodos mediastínicos aumentados de tamaño. Espondilosis y cambios degenerativos multisegmentarios. Diafragmas discontinuos en las regiones posteriores, con leve ascenso bilateral de tejido adiposo y polos renales superiores en segmento posterior.
Impresión: Pequeño nódulo pulmonar derecho sin cambios. Signos de leve bronquiolitis infecciosa en el lóbulo inferior derecho. Resto del estudio sin variaciones